TOMOGRAFÍA COMPUTADA DE TÓRAX
DESCRIPCIÓN DE HALLAZGOS: Árbol traqueo-bronquial principal permeable. No se observa imágenes de condensación. Tenues opacidades lineales subpleurales derechas. Nódulo en vidrio esmerilado de 8 mm en el segmento apical del lóbulo superior derecho (imagen 74), sin cambios significativos respecto a estudios previos. No han aparecido nuevos nódulos. Superficies pleurales y pericardio sin alteraciones. Corazón de tamaño normal. Grandes vasos mediastínicos de trayecto y calibre conservado. No se observa adenopatías mediastínicas, hiliares ni axilares. Esqueleto torácico sin lesiones traumáticas ni infiltrativas evidentes. Nódulo de Schmorl en el cuerpo vertebral T8. Pequeño quiste hepático de 5 mm, sin cambios.
IMPRESIÓN: Nódulo en vidrio esmerilado del lóbulo superior derecho, sin cambios.